Informe de TC de tórax

Hallazgos:
Arbol tráqueo-bronquial principal permeable. No se observan imágenes de condensación ni nódulos sospechosos. Densidades curvilíneas subpleurales en ambos lóbulos inferiores, que persisten en decúbito prono. No se observa derrame pleural. Pericardio sin alteraciones. Corazón de tamaño normal. Grandes vasos mediastínicos de calibre y trayecto normales. catéter central cuyo extremo distal se ubica en vena cava superior. No se observa linfonodos mediastínicos aumentados de tamaño. Esqueleto torácico sin lesiones óseas traumáticas ni destructivas.

Impresión diagnóstica:
Estudio sin evidencias de diseminación intratorácica de cáncer cérvico-uterino. Las densidades lineales subpleurales pueden corresponder a manifestación incipiente de toxicidad a drogas.